Tomografía computada de tórax
Hallazgos: Árbol traqueo-bronquial principal permeable. Engrosamiento de la paredes bronquiales asociado a bronquiectasias bilaterales de predominio de lóbulos inferiores. Condensaciones atelectásicas a nivel del lóbulo medio y ambos lóbulos inferiores asociadas a la presencia de opacidades centrolobulillares de predominio en segmentos basales, mayor a izquierda. No se observan nódulos mayores de 4 mm. Se identifican algunas placas de engrosamiento pleural a derecha, parcialmente calcificadas, ubicadas algunas de ellas en relación a los focos de condensación previamente descritos. No se identifica derrame pleural. Pericardio sin alteraciones. Corazón de tamaño normal. Grandes vasos mediastínicos de trayecto y calibre normales. Ateromatosis cálcica de aorta. Linfonodos prominentes a nivel paratraqueal inferior derecho, de hasta 9 mm. Esqueleto torácico sin lesiones traumáticas ni infiltrativas evidentes. Colelitiasis. En forma incidental se observa una imagen nodular densa en relación a la glandula suprarrenal derecha, no evidente en estudio previo, que mide 48 x 25 x 43 mm, sugerente de hematoma, sin identificarse extravasaciones del medio de contraste que sugieran sangrado activo.
Impresión diagnóstica: Bronquiectasias bilaterales. Condensaciones atelectasicas asociadas a placas de engrosamiento pleural calcificadas que puedenestar en contexto de exposición a asbesto. Signos de bronquiolitis respiratoriaen relación a ambos lóbulos inferiores posiblemente de origen inflamatorio-infeccioso. Imagen sugerente de hematoma suprarrenal derecho. Ateromatosis cálcica de aorta Colelitiasis